Tomografía computada de tórax
Descripción de hallazgos: Adecuado contraste de arteria pulmonar y ramas principales. Pequeños defectos de llene centrales en ramas subsegmentarias basales posteriores del lóbulo inferior izquierdo, compatibles con trombos. Tronco de la arteria pulmonar de calibre normal, mide 22 mm. Corazón de tamaño conservado, con una relación VD - VI menor de 1. Aorta torácica de calibre normal, permeable. Origen de los tronco supraaórticos sin alteraciones. Linfonodos mediastínicos paratraqueales superiores e inferiores derechos, prevasculares, hiliares derechos y supraclaviculares izquierdos levemente aumentados de tamaño hasta 12 mm en región hiliar derecha, sin cambios. Vía aérea principal permeable. Engrosamiento del intersticio axial y periférico del pulmón derecho. Nódulo pulmonar sólido de 5 mm en segmento anterior del lóbulo superior derecho, sin cambios. Disminución del derrame pleural derecho, el cual presenta en su espesor algunas burbujas y algunos lóculos hacia anterior, de menor tamaño que en examen previo. Tubos de drenaje pleurales con extremo en la región posteroapical y otro en la región basal. Leve enfisema de las partes blandas de la pared torácica derecha.
Impresión: Tromboembolismo pulmonar subsegmentario izquierdo, sin signos de sobrecarga ventricular. Empiema pleural derecho tratado en disminución. Adenopatías supraclaviculares, hiliares derechas y mediastínicas bilaterales sin cambios. Nódulo pulmonar derecho de naturaleza indeterminada. Signos de edema intersticial pulmonar derecho.